TC de tórax

Descripción de hallazgos:
Árbol tráqueo-bronquial principal permeable. Grandes vasos mediastínicos de trayecto y calibre normal. Pulmones bien insuflados, sin imágenes de condensación. Se observan tres pequeños nódulos sólidos en el segmento apical del lóbulo superior derecho y en el segmento basal posterior del lóbulo inferior derecho e izquierdo todos menores a 4 mm. Banda atelectásica lingular inferior. No se observa derrame pleural. No se observa linfonodos mediastínicos aumentados de tamaño. Corazón de tamaño normal. Placas de ateroma calcificado en el plano valvular aórtico. Cambios degenerativos multisegmentarios en columna dorsal.

Impresión diagnóstica:
Nódulos pulmonares de naturaleza indeterminada.